TOMOGRAFÍA COMPUTADA DE TÓRAX
DESCRIPCIÓN DE HALLAZGOS: Árbol tráqueo-bronquial principal permeable. Pulmón izquierdo disminuido de volumen, sin cambios. Imágenes lineales parenquimatosas en lóbulo superior izquierdo, compatibles con secuelas de neumonitis actínica, sin cambios respecto a examen previo. Pequeño nódulo completamente calcificado en el LSI, de aspecto benigno. Grandes vasos mediastínicos de trayecto y calibre normal. No se observa derrame pleural, ni neumotórax. No se observa linfonodos mediastínicos aumentados de tamaño. Corazón de tamaño normal. Fracturas consolidadas del arco anterior de la 3° y 4° costillas izquierdas, con deformidad leve asociada.
IMPRESIÓN: Secuelas de neumonitis actínica en LSI, sin variación en comparación a examen previo. Fracturas costales izquierdas antiguas.